HALLAZGOS: Árbol tráqueo-bronquial principal permeable. Grandes vasos mediastínicos de trayecto y calibre normal. Enfisema centrolobulillar de predominio en ambos vértices pulmonares. Engrosamiento intralobulillar bilateral, asociado a bronquiectasias por tracción y opacidades en vidrio esmerilado, con algunas áreas de panalización de distribución parcheada y de predominio subpleural. Dos nódulos de 3 mm en el segmento apical lóbulo superior derecho y otro de igual tamaño en el segmento apicoposterior del lóbulo superior izquierdo En la base izquierda se observa una condensación con algunos bronquios con secreciones en su interior. En el lóbulo medio del pulmón derecho se observan 3 nódulos de 5 mm, dos de ellos ubicados en la cisura y aplanados, de aspecto benigno. Nódulo de 5 mm en el segmento anteromedial del lóbulo inferior izquierdo. No se observa derrame pleural. No se observa linfonodos mediastínicos aumentados de tamaño. Corazón de tamaño normal. Placas calcificadas parietales aorticas
IMPRESIÓN: Enfisema pulmonar. Signos tomográficos de enfermedad pulmonar intersticial con hallazgos de fibrosis que impresionan relacionados al uso de tabaco. Condensación en el lóbulo inferior izquierdo que puede corresponder a un foco infeccioso Nódulos de naturaleza indeterminada.